Hallazgos:
Árbol traqueobronquial principal permeable. No se observan imágenes de condensación ni nódulos pulmonares. Superficies pleurales y pericardio sin alteraciones. Corazón de tamaño normal. Grandes vasos mediastínicos de calibre y trayecto conservado. No se observan adenopatías mediastínicas. Esqueleto torácico sin lesiones traumáticas infiltrativas evidentes.

Impresión diagnóstica:
Examen negativo para diseminación torácica.